Descripción de hallazgos:
Vía aérea principal permeable, con secreciones traqueales y ocupación por densidad de partes blandas de bronquio intermedio y lobar inferior derecho. Se ha instalado un tubo de drenaje pleural derecho con extremo distal en receso posteromedial basal. Disminución significativa del derrame pleural derecho con componente cisural, actualmente leve, con aparición de moderado neumotórax con presencia de algunas loculaciones con niveles hidroaéreos de hasta 40 mm principalmente laterales. Persiste extenso engrosamiento nodular de predominio posterior y basal de la pleural parietal y visceral a derecha, de aspecto neoplásico. Moderado derrame pleural izquierdo de mayor cuantía, sin signos de loculación. Moderado derrame pericárdico, de similar cuantía. Engrosamiento septal y del intersticio peribronquial difuso a derecha, asociado a opacidades en vidrio esmerilado algunas de morfología nodular y focos condensantes en parénquima pulmonar reexpandido. Atelectasia parcial del LID. Condensación masiforme de 38 x 30 mm en segmento posterior del LSD. Opacidades nodulares sólidas ipsilaterales de distribución aleatoria, destaca una en LM con centro hipodenso de 25 mm. Engrosamiento y cambios edematosos de la pared torácica derecha de hasta 30 mm de espesor. Adenopatía paratraqueal superior de 14 mm y epipericárdicas derechas de 15 mm. Linfonodo periesofágico prominente de 7 mm. Dilatación de tronco de la arteria pulmonar de 31 mm, sin cambios. Aorta ascendente de hasta 37 mm. Ateromatosis aórtica y de troncos supraaórticos. Corazón de tamaño normal. Calcificaciones coronarias. Catéter venoso central derecho con extremo distal en vena cava superior. Resto sin cambios significativos que consignar.

Impresión:
Moderado hidroneumotórax derecho parcialmente loculado. Moderado derrame pleural izquierdo, de mayor cuantía. Extenso engrosamiento nodular pleural derecho de aspecto neoplásico. Condensación masiforme en lóbulo superior derecho asociados a opacidades nodulares de menor tamaño ipsilaterales, también de aspecto neoplásico. Adenopatías paratraqueal y epipericárdicas. Engrosamiento y cambios edematosos de la pared torácica derecha. Moderado derrame pericárdico. Leve dilatación del tronco de la arteria pulmonar y de la aorta ascendente. Resto sin cambios.